Informe de TC de tórax

Hallazgos:
Evaluar posición del tubo. Hallazgos. Vía aérea principal permeable. Tubo traqueal a 31 mm de la carina, con extremo distal apoyado en la pared lateral derecha de la tráquea. Imágenes en banda, posiblemente atelectásicas bibasales. Mínimo engrosamiento septal liso pulmonar bilateral, que puede ser congestivo. Pequeño quiste aéreo en el lóbulo superior derecho. No se observa derrame pleural ni neumotórax. Glándula tiroides algo aumentada de tamaño. Grandes vasos mediastínicos de calibre conservado. Calcificaciones parietales aórticas y de los troncos supraaórticos. Corazón aumentado de tamaño a expensas de las aurículas. Calcificaciones coronarias. No se observa derrame pericárdico. No se identificaron adenopatías. Sin lesiones óseas de carácter agresivo.